TC DE TÓRAX

DESCRIPCIÓN DE HALLAZGOS:
Árbol traqueo-bronquial principal permeable. Pequeños traqueoceles posterolaterales derechos. Vía aérea principal permeable. No se observa focos de condensación. Nódulos pulmonares bilaterales (al menos 9), el mayor de 6 mm en el segmento anterior del lóbulo superior derecho. No se observa derrame pleural. Aorta torácica aumentada de calibre, mide aproximadamente 40 mm en la porción ascendente y presenta algunas placas de ateroma parcialmente calcificadas parietales, así como en troncos supraaórticos. Corazón de tamaño normal. Calcificaciones en arterias coronarias. Linfonodos mediastínicos de tamaño normal.

IMPRESIÓN:
Nódulos pulmonares bilaterales de naturaleza indeterminada. Dilatación de aorta ascendente. Ateromatosis cálcica aórtica, de troncos supraaórticos y de arterias coronarias.